Informe de TC de tórax
Hallazgos: Árbol traqueo-bronquial principal permeable. Pulmones adecuadamente insuflados, sin imágenes de condensación ni nódulos. Superficies pleurales y pericardio sin alteraciones. Corazón de tamaño normal. Grandes vasos mediastínicos de trayecto y calibre normales. Se observan algunas linfoadenopatías mediastínicas anteriores, que miden hasta 15 mm de diámetro mayor. Esqueleto torácico sin lesiones. Alteraciones abdominales informadas en TC de abdomen y pelvis contemporáneo.
Impresión: Algunas linfoadenopatías mediastínicas anteriores, de aspecto inespecífico.